TC de tórax

Hallazgos:
Árbol traqueo-bronquial principal permeable. Pulmones adecuadamente insuflados, sin imágenes de condensación ni nódulos sospechosos. Pequeños nodulos calcificados de aspecto benigno. Superficies pleurales y pericardio sin alteraciones. No se observa derrame pleural. Corazón de tamaño normal. Calcificaciones coronarias. Aorta y arteria pulmonar de calibre normal. Escasas calcificaciones parietales aorticas. No se observa adenopatías mediastínicas ni hiliares. Foco de esclerosis en los elementos posteriores de T4. Secuelas de fracturas antiguas costales izquierdas. Marcapasos bicameral en región pectoral izquierda, con extremos en aurícula y ventrículo derechos.

Impresión:
Ateromatosis calcica aorto-coronaria. Foco esclerótico en los elementos posteriores de T4, inespecífico.